HALLAZGOS: Árbol traqueo bronquial principal permeable. Pulmones bien insuflados. No se observa imágenes de condensación ni nódulos mayores a 3 mm. Superficies pleurales y pericardio sin alteraciones. Grandes vasos supra aórticos de origen y calibre conservados. No se identifican placas calcificadas en la aorta torácica. Corazón de tamaño normal. Calcificaciones coronarias de la descendente anterior. En ventana ósea se identifican fracturas en arcos costales anteriores derechos, consolidadas. No se observan imágenes infiltrativas. En cortes de abdomen superior, se identifican lesiones hipodensas hepáticas, con aumento de volumen de ambos riñones, con lesiones de densidad heterogénea.
IMPRESIÓN DIAGNÓSTICA: Calcificaciones coronarias en la arteria descendente anterior.